Tomografía computada de tórax
Hallazgos: Arbol traqueobronquial principal permeable. Opacidades nodulares de 2 mm en la língula (imagen 152, 166 y 219) y en LM (imágenes 181, 207 y 221), sugerentes de impactaciones mucosas, la mayoría sin cambios. No se observan focos de condensación ni nódulos pulmonares sospechosos. Superficies pleurales sin alteraciones. Corazón de tamaño normal. No se observa derrame pericárdico. Grandes vasos mediastínicos de trayecto y calibre normal. Como variante anatómica la arteria vertebral izquierda nace del arco aórtico. Finas calcificaciones en arco y en región sinusal aórtica. No se observan linfonodos mediastínicos mayores de 10 mm. Esqueleto óseo torácico sin lesiones de aspecto agresivo evidentes. Cambios degenerativos de columna dorsal.
Impresión diagnóstica: Sin evidencia de diseminación torácica del primario conocido. Leve ateromatosis aórtica.